Informe de TC de tórax
Hallazgos: Vía venosa central subclavia derecha con su extremo distal en vena cava superior. Cateter yugular derecha, con su extremo distal en ventrículo derecho. Sonda enteral con su extremo distal en cavidad gástrica. Vasos supraaórticos y arco aórtico de calibre conservado. El tronco de la arteria pulmonar presenta un calibre de hasta 29 mm. Tubo endotraqueal bien posicionado. Pequeño nódulo en vidrio esmerilado en el segmento anterior del lóbulo superior derecho de 6 mm de diámetro. Foco de condensación y atelectasia del lóbulo inferior derecho, de mayor cuantía que en examen previo. El lumen del bronquio lobar inferior derecho se observa ocupado por secreciones. Foco de condensación y atelectasia del lóbulo inferior izquierdo, con broncograma aéreo. Derrame pleural bibasal de leve mayor cuantía que en examen previo. Corazón aumentado de tamaño. Linfonodos paratraqueales derechos. No se observa derrame pericárdico.
Impresión diagnóstica: Atelectasia y condensación de ambos lobulos inferiores, con tapon mucoso en el bronquio del lobulo inferior derecho. Leve derrame pleural bilateral. Cardiomegalia.